Tomografía computada de tórax
Descripción de hallazgos: Árbol traqueo-bronquial principal permeable. No se observa imágenes de condensación. No se observa nódulos de carácter sospechoso. Opacidades reticulares subpleurales finas, bilaterales, asociadas a atenuación en vidrio esmerilado y algunas bronquiolectasias por tracción, de predominio inferior y posterior. Todos estos cambios han aumentado respecto de estudio previo. No se observa panalización. Bandas atelectásicas bibasales, mayores en el segmento basal posterior del lóbulo inferior derecho. Superficies pleurales y pericardio sin alteraciones. Corazón de tamaño normal. Grandes vasos mediastínicos de trayecto y calibre normal. Leve dilatación de arterias bronquiales desde la aorta descendente. Un linfonodo hiliar derecho de 9 mm, redondeado, que en examen previo estaba presente, medía 6 mm y morfología normal. No se observa otros linfonodos mediastínicos aumentados de tamaño. Cambios degenerativos multisegmentarios de la columna dorsal, sin evidencias de lesiones óseas traumáticas ni destructivas. Pequeño nódulo tiroideo derecho. Reservorio quimioterapia en región pectoral derecha, con extremo distal de catéter en vena cava superior.
Impresión diagnóstica: Examen sin hallazgos de diseminación de primario conocido en el pulmón. Linfonodo hiliar derecho levemente aumentado de tamaño, inespecífico. Signos de enfermedad pulmonar intersticial difusa con algunos elementos de fibrosis, mayor que en examen previo. Nódulo tiroideo derecho.